TC de tórax
Hallazgos: Adecuado contraste de la arteria pulmonar y sus ramas, no se observa defectos de llene sugerentes de trombos. El tronco arterial pulmonar de calibre normal. Corazón de tamaño normal, no se observa derrame pericárdico. Calcificaciones en arterias coronarias. Aorta permeable, con placas de ateroma calcificadas y no calcificadas parietales. No se observaron adenopatías. Leve a moderado derrame pleural bilateral, con densidad de agua y sin signos de loculación. Ascenso del hemidiafragma derecho. Catéter yugular derecho con extremo distal en vena cava superior. Sonda enteral avanzada a abdomen. Vía aérea principal permeable. Vidrio esmerilado parcheado de predominio periférico en los lóbulos superiores y lóbulo medio. Atelectasia parcial de los lóbulos inferiores. Sin lesiones óseas de carácter destructivo traumático.
Impresión: Sin evidencia tromboembolismo pulmonar. Focos de vidrio esmerilado bilaterales, que pueden ser de origen inflamatorio. Atelectasia de los lóbulos inferiores. Derrame pleural bilateral moderado. Ateromatosis aortocoronaria.